TC de tórax
Hallazgos: Vía aérea principal permeable. No se observan focos de condensación. Mínimo enfisema centrolobulillar y paraseptal bilateral. En los segmentos basales posteriores, basal medial derecho y basal antero-medial izquierdo se observa engrosamiento liso de septos interlobulillares y algunos pequeños nódulos aislados, en vidrio esmerilado, de naturaleza indeterminada; el mayor de ellos mide 7mm y se encuentra en el segmento basal posterior derecho. No se observan otros nódulos. Estas imágenes no eran visibles en tomografia computada previa realizada en otro centro. No se observa derrame pleural ni neumotórax. Grandes vasos mediastínicos de trayecto y calibre normales. Cámaras cardíacas de contornos y tamaño normales. Mínima cantidad de líquido pericárdico. Linfonodos paratraqueales derechos de hasta 10 mm.
Impresión: Pequeños nódulos bibasales en vidrio esmerilado y aumento de grosor septal cuya naturaleza no es posible precisar, posiblemente por cuadro inflamatorio. Se sugiere control.